Tomografía computada de tórax

Hallazgos:
Árbol traqueo bronquial principal permeable. Algunos tapones mucosos subsegmentarios (imagen 190). No se observan focos de condensación ni nódulos sospechosos. Pequeños nódulos calcificados bilaterales benignos. Superficies pleurales y pericardio sin alteraciones. Grandes vasos mediastínicos de trayecto y calibre normales. Corazón de tamaño normal. No se observan linfonodos mediastínicos aumentados de tamaño. No se observa lesiones óseas de aspecto agresivo. Hemangioma de cuerpo vertebral T10 sin significado patológico actual. Cambios degenerativos multisegmentarios de la columna cervicodorsal. Cálculo en la vesícula biliar 26 mm.

Impresión:
Sin evidencia de diseminación torácica. Colecistolitiasis.